Descripción de hallazgos:
Árbol traqueo-bronquial principal permeable. No se observa imágenes de condensación. Se observan algunos pequeños nódulos en vidrio esmerilado en forma bilateral y un nódulo sólido basal izquierdo de 4 mm (imagen 243). Opacidad nodular focal de 7 mm en el lado en el segmento anterior de lóbulo superior izquierdo (imagen 55) Algunas densidades lineales irregulares apicales derechas y en el segmento anterior del lóbulo superior izquierdo, de aspecto secuelar actínico. Trazas de enfisema centrolobulillar bilateral. Superficies pleurales y pericardio sin alteraciones. Corazón de tamaño normal. Grandes vasos mediastínicos de calibre y trayecto conservados. Ateromatosis calcificada aortocoronaria. No se observa linfonodos mediastínicos mayores a 10 mm. Cambios degenerativos de columna dorsal. No se identifican lesiones óseas infiltrativas ni destructivas. Pequeña hernia hiatal por deslizamiento. Clips metálicos y calcificaciones en ambas regiones mamarias.

Impresión:
Pequeño nódulos en vidrio esmerilado bilaterales y un nódulo sólido basal izquierdo, indeterminados. Mínimo nfisema pulmonar. Ateromatosis calcificada aortocoronaria Pequeña hernia hiatal.